Hallazgos: Árbol traqueo bronquial principal permeable. En la cisura mayor izquierda se identifican dos nódulos pulmonares alargados, de hasta 6 y 5 mm. con aspecto de linfonodos. Pequeño nódulo de 4 mm en el segmento anteromedial del lóbulo inferior izquierdo. En ambos pulmones se observan algunas opacidades lineales de distribución periférica, que persisten después de los cortes en prono y que son más destacadas en las regiones posteriores e inferiores. En los lóbulos inferiores se aprecian algunas bronquiectasias asociadas a este patrón lineal. Cavidades cardíacas de tamaño habitual. Aorta de trayecto y calibre normal. No observo adenopatías mediastínicas. Linfonodos mediastínicos calcificados. No observo derrame pleural ni neumotórax.
Impresión: Signos de enfermedad pulmonar intersticial que puede estar relacionada al tabaco. Nódulo en el lóbulo inferior izquierdo de aspecto tomográfico indeterminado